Informe de TC de tórax

Hallazgos:
Examen técnicamente adecuado, con buena opacificación de la arteria pulmonar y sus ramas. No se observan defectos de llene en el árbol arterial pulmonar compatibles con trombos. Tronco de la arteria pulmonar de 31 mm de diámetro. Corazón aumentado de tamaño, con relación VD/VI < 1. Aorta de calibre normal, con placas de ateroma calcificadas. No se observa derrame pleural ni pericárdico. Linfonodos mediatínicos e hiliares levemente aumentados de tamaño. Árbol traqueo-bronquial principal permeable. Pulmones de volumen disminuido, con patrón reticular difuso, predominantemente en lóbulos inferiores y periférico, asociado a panalización y a bronquiectasia-bronquielectasias por tracción. No se observan focos de condensación.

Impresión:
Examen negativo para tromboembolismo pulmonar. Signos de hipertensión pulmonar. Leve cardiomegalia. Enfermedad pulmonar difusa con patrón UIP Ateromatosis aórtica.